Informe de TC de tórax
Descripción de hallazgos: Aneurisma de la aorta toráxica ascendente y descendente. Trombo mural de hasta 15 mm de espesor en la aorta toráxica descendente. Ateromatosis cálcica aortica. Medidas de la aorta: Segmento Medida (mm) Anillo valvular aórtico 27 Porción sinusal 40 Unión sino-tubular 37 Aorta ascendente proximal 47 Aorta ascendente distal 50.2 Arco aórtico transverso 49 Arco aórtico distal 44 Istmo 41 Aorta descendente 42 Aorta infradiafragmática 29 Aorta a la altura del tronco celíaco 27 Aorta a la altura de la arteria mesentérica superior 25 Aorta a la altura de las arterias renales 23 Aorta infrarrenal 22 Tronco de la arteria pulmonar de 24 mm de diámetro. Corazón de tamaño normal. Linfonodos mediastínicos de tamaño normal. Superficies pleurales y pericardio sin alteraciones. Árbol traqueo-bronquial principal permeable. Atelectasias subsegmentarias bibasales. No se observan imágenes de condensación ni nódulos. Esqueleto torácico sin lesiones.
Impresión: Aneurisma de la aorta toráxica ascendente y descendente con trombo mural, sin signos de complicación. Ateromatosis cálcica aórtica.